INFORME DE TC DE TÓRAX
HALLAZGOS: Masa pulmonar central de 49 x 47 mm de diámetro en el lóbulo superior derecho. Por su borde medial contacta con el bronquio segmentario anterior y posterior englobandolos parcialmente aunque sin obstruirlos. En situación precarinal se observa una adenopatía de 12 mm el eje menor. Linfonodos menores de milímetro de diámetro en situación paratraqueal, aortopulmonar y prevascular. Grandes vasos mediastínicos de trayecto y calibre normales. Calcificaciones parietales aórticas. Corazón de tamaño normal. Pericardio fino. Nódulos hipodensos en el lóbulo tiroideo izquierdo, de 7 a 8 mm de diámetro. Nódulo mamario inferior derecho de 22 m de diámetro. Pequeñas hernias diafragmáticas posteriores.
IMPRESIÓN DIAGNÓSTICA: Masa pulmonar central del lóbulo superior derecho. Adenopatía hiliar derecha.